Tomografía computada de tórax

Hallazgos:
Árbol traqueo-bronquial permeable con tubo endotraqueal. Leve enfisema de partes blandas en la región cervical inferior y en la pared torácica anterior Vía venosa yugular derecha con extremo distal en vena cava superior Sonda enteral con extremo distal gástrico Se observa focos de relleno alveolar con broncograma aéreo en ambos lóbulos inferiores. Derrame pleural bilateral de escasa cuantía. foco de vidrio esmerilado en el segmento lateral del lóbulo medio. No se observa nódulos mayores a 4 mm Corazón aumentado de tamaño. leve derrame pericardio Prótesis valvular aortica, y tubo denso de reemplazo de aorta ascendente. Moderada cantidad de líquido anterior a la aorta ascendente, hallazgo postquirúrgico habitual. Electrodos de estimulación epicárdica en relación a la orejuela y pared libre del VD. Dilatación del tronco de arteria pulmonar hasta 34 mm. No se observa linfonodos mediastínicos aumentados de tamaño Esqueleto torácico sin lesiones.

Impresión:
Focos de condensación de ambos lóbulos inferiores. Escaso derrame pleural bilateral. Cardiomegalia. Signos de hipertensión pulmonar.